TC DE TÓRAX

HALLAZGOS:
Árbol tráqueo-bronquial principal permeable. Grandes vasos mediastínicos de trayecto y calibre normal. Pulmones bien insuflados, sin sombras de condensación. Nódulos pulmonares bilaterales que han disminuido de tamaño al comparar con examen anterior Se comparan cuantitativamente los nódulos ubicados en los siguientes segmentos: SEGMENTO MEDIDA (mm) 18 Junio Apicoposterior LSI 4 5 Basal posterior LII 3 8 Posterior LID 4 7 Basal lateral LID 3 6 No se observa derrame pleural. No se observa linfonodos mediastínicos aumentados de tamaño. Corazón de tamaño normal.

IMPRESIÓN:
Disminución de tamaño de los nódulos pulmonares.